Tomografía computada de tórax

Hallazgos:
Árbol traqueo-bronquial principal permeable. Leve de engrosamiento traquebronquial. No se observan focos de condensación ni nódulos mayores de 5 mm. Superficies pleurales y pericardio sin alteraciones. Corazón de tamaño normal. Grandes vasos mediastínicos de trayecto y calibre conservado. No se observan linfonodos mediastínicos mayores de 10 mm. Esqueleto torácico sin lesión de aspecto agresivo ni infiltrativas.

Impresión diagnóstica:
Resolución completa de la neumonía multifocal.